TC de tórax

Hallazgos:
Tráquea y bronquios principales permeables de calibre normal. Pulmones adecuadamente insuflados, destaca un patrón reticular asociado a opacidad en vidrio esmerilado en estas mismas áreas, que compromete la corteza de los segmentos basales de lóbulos inferiores, sin panal, ni bronquiectasias por tracción. Se asocia a tenues opacidades centro lobulillares en lóbulos superiores. Bula aislada en el lóbulo inferior derecho de 10 mm. Nódulo de 6 mm en segmento anterior del lóbulo superior derecho, mal delimitado (imagen 51). Nódulo de 6 mm en lóbulo inferior izquierdo (imagen 67). Corazón de tamaño normal. Pericardio fino, sin derrame ni calcificaciones, prominente tejido adiposo epicárdico que alcanza un espesor de hasta 18 mm, en relación a la pared anterior y región apical del ventrículo izquierdo, sin mostrar masas o colecciones asociadas. Las imágenes del abdomen superior, muestran esteatosis hepática difusa. Como variante se observa lipomatosis del septo interauricular, con un espesor de 7 mm. Calcificaciones escasas del arco aórtico, aorta ascendente y de arterias coronarias.

Impresión:
Las alteraciones a nivel pulmonar plantean bronquiolitis respiratoria asociada a neumonia intersticial (RB-ILD). Lipomatosis epicárdica. Pericardio de aspecto normal a esta modalidad de estudio. Esteatosis hepática difusa.